TC de tórax

Descripción de hallazgos:
Árbol traqueobronquial principal permeable. Pequeños focos de vidrio esmerilado segmentos basales posteriores bilaterales. Superficies pleurales y pericardio sin alteraciones. Pequeño nódulo pulmonar sólido con una calcificación puntiforme, que mide 4 mm, en el segmento basal lateral del lóbulo inferior izquierdo (imagen 292) Corazón de tamaño normal. Grandes vasos mediastínicos de trayecto de calibre normal. No se identifican linfonodos mediastínicos mayores de 10 mm. No se observan lesiones óseas de aspecto agresivo. En los segmentos visibles del abdomen se identifica colecistolitiasis calcificada.

Impresión diagnóstica:
Pequeños focos en vidrio esmerilado bibasales, que pueden corresponder a hipoventilación o a proceso inflamatorio-infeccioso inicial. Los hallazgos son inespecíficos para Covid. Nódulo pulmonar sólido de naturaleza indeterminada. Colecistolitiasis